INFORME DE TC DE TÓRAX

HALLAZGOS:
Vía aérea principal permeable. No se observa foco de condensación. Opacidades pulmonares reticulares bilaterales de predominio periférico y basal, asociadas a tenue vidrio esmerilado y escasas bronquioloectasias por tracción. No se observa panalización. No se observa nódulos pulmonares sospechosos. No se observa derrame pleural. Grandes vasos mediastínicos de calibre conservado, con extensas calcificaciones parietales en la raíz aórtica, así como en arco aórtico y en menor medida en aorta descendente. Corazón de tamaño conservado. Severas calcificaciones en arterias coronarias. Linfonodos mediastínicos de tamaño normal. Nódulo hipodenso tiroideo derecho de 5 mm. Gruesas calcificaciones en plano valvular aortica Pequeña imagen focal hipodensa hepática derecha de 5 mm, posiblemente quiste.

IMPRESIÓN:
Signos de enfermedad pulmonar difusa, con leve fibrosis. Severa ateromatosis cálcica aórtica con compromiso de la raíz y de arterias coronarias. Signos de valvulopatía aórtica.